TC de tórax

Hallazgos:
Tráquea y bronquios principales permeables. Extensas bronquiectasias y bronquiolectasias por tracción bibasales asociadas a opacidades en vidrio esmerilado y algunas zonas de parcheado alveolar en cisura mayor derecha, que ya estaban presentes en examen previo de 06/10/2014. Se observa infiltrado lineal reticular subpleural periférico de predominio en lóbulo superiores, sin cambios. No se identifica condensación ni nódulos. Superficies pleurales lisas. Corazón de tamaño normal. Pericardio sin alteraciones. Grandes vasos mediastínicos de calibre conservado. El tronco de la arteria pulmonar mide 25 mm. Dilatación de arterias bronquiales. Ateromatosis marginal aórtica y coronaria. No se visualiza linfonodos mediastínicos aumentados de tamaño. Esqueleto visible sin lesiones destructivas. Osteofitos difusos. Esófago dilatado. En el segmento VII - VIII se identifica imagen hipodensa de 8 mm, sin cambios. Moderada dilatación de la vía biliar extrahepática, el colédoco mide 12 mm, sin cambios respecto a examen previo.

Impresión:
Examen sin hallazgos sugerentes de neumonía. Compatible con enfermedad pulmonar intersticial tipo fibrosis no UIP, sin cambios significativos al comparar con estudio anterior Ateromatosis aórtica y coronaria. Moderada dilatación del esófago torácico.